Informe de TC de tórax
Antecedentes: Dificultad respiratoria. Obs tromboembolismo pulmonar.
Hallazgos: En el territorio vascular pulmonar no se observan defectos de llene que sugieran trombos. El tronco de la arteria pulmonar de calibre conservado. Corazón de tamaño normal sin signos sobrecarga derecha. No se observan trombos intracavitarios. Aorta de trayecto y calibre conservado. Placas de ateroma en la pared aórtica y arterias coronarias. Linfonodos hiliares y arteria de tamaño normal. Tráquea y bronquios permeables. Opacidades lineales irregulares y peribronquiales bilaterales de predominio basal asociado leve dilatación bronquiolar. No se observa derrame pleural. Estructura ósea sin lesiones destructivas o infiltrativas.
Impresión diagnóstica: Examen sin evidencia de tromboembolismo pulmonar. Opacidades lineales y peribronquiales bibasales que pueden corresponder a una respuesta inflamatoria pulmonar no específica. No observo signos de compromiso infeccioso.